TC de tórax
Descripción de hallazgos: Árbol tráqueo-bronquial principal permeable. Pequeño traqueocele en la pared posterolateral derecha de la traquea proximal. Grandes vasos mediastínicos de trayecto y calibre normal. Pulmones bien insuflados, sin sombras de condensación ni nódulos. No se observa derrame pleural. No se observa linfonodos mediastínicos aumentados de tamaño. Corazón de tamaño normal.
Impresión: Examen sin hallazgos patológicos significativos.